Informe de TC de tórax
Antecedentes: Cáncer de colon IV, se compara con exámenes previos, último de junio de 2018.
Hallazgos: Vía aérea principal permeable. No se observa focos de condensación. Persiste nódulo pulmonar en el segmento basal anteromedial del lóbulo inferior izquierdo completamente calcificado, sin cambios. No han aparecido otros nódulos. No se observa derrame pleural. Grandes vasos mediastínicos de calibre conservado. Reservorio de quimioterapia en región pectoral derecha, con extremo distal de catéter en vena cava superior. Corazón de tamaño normal. No se observa derrame pericárdico. No se observa adenopatías. Algunos linfonodos mediastínicos e hiliares izquierdos calcificados. Esqueleto torácico sin lesiones traumáticas o destructivas.
Impresión: Examen sin evidencias de diseminación secundaria y sin variaciones.